INFORME DE TC DE TÓRAX

HALLAZGOS:
Árbol traqueo-bronquial principal permeable. No se observa focos de condensación ni nódulos pulmonares de carácter sospechoso. Superficies pleurales y pericárdica sin alteraciones. Corazón de tamaño normal. Grandes vasos mediastínicos de calibre y trayecto normales. No se identifica adenopatías mediastínicas ni hiliares. Linfonodos retropectorales y axilares izquierdos aumentados de tamaño, hasta 15 mm en el eje corto, con pérdida de su morfología e hilio graso normales. Leve aumento de densidad y de volumen de la mama izquierda Esqueleto torácico sin lesiones traumáticas ni infiltrativas evidentes. Engrosamiento del plano cutáneo de la mama izquierda.

IMPRESIÓN DIAGNÓSTICA:
Sin evidencias de diseminación pulmonar ni mediastínica de primario conocido. Adenopatías axilares y retropectorales izquierdas.